HALLAZGOS:
Examen con adecuada opacificación de la arteria pulmonar y sus ramas. No se identifican defectos de llene en el tronco, ramas principales y segmentarias de la arteria pulmonar sugerentes de trombos. Signos de sobrecarga de cavidades derechas, caracterizado por una relación VD/VI mayor a 1, asociado a aumento de calibre del tronco de la arteria pulmonar, que mide hasta 36 mm. Resto de grandes vasos mediastínicos de calibre conservado, permeables. Placas de ateroma calcificados y no calcificadas en arco aortico irregulares y polipoideas, de aspecto vulnerable. Calcificaciones en arterias coronarias , en planos valvular mitral y aórtico. Corazón aumentado de tamaño. Leve derrame pericárdico. Se identifican linfonodos paratraqueales superiores e inferiores derechos y paraaórticos aumentados de tamaño, que miden hasta 15 mm. Tubo traqueal con extremo a 33 mm de la carina. Secreciones en traquea, bronquios principales y segmentarios. Se observa extensa opacidad en vidrio esmerilado y en relleno alveolar, bilaterales, de predominio central, más confluentes hacia el pulmón derecho. Moderado derrame pleural bilateral, asociado a atelectasia pasiva de ambos lóbulos inferiores. Esqueleto óseo sin lesiones destructivas. Catéter venoso yugular izquierdo con su extremo en vena cava superior. Sonda enteral con su extremo en estómago.

IMPRESIÓN:
Examen negativo para tromboembolismo pulmonar. Extensa opacidad en vidrio esmerilado y relleno alveolar centrales y bilaterales. Moderado derrame pleural bilateral. Leve derrame pericárdico. Signos de sobrecarga de cavidades derechas e hipertensión pulmonar. Ateroesclerosis aortocoronaria.